TC de tórax
Hallazgos: Árbol tráqueo-bronquial principal permeable. Grandes vasos mediastínicos de trayecto y calibre normal. Pulmones bien insuflados. Focos de condensación en segmentos basales de ambos campos pulmonares, mayor a derecha. Nódulo sólido en el segmento ápicoposterior de 8mm. Leve derrame pleural bilateral simétrico. Laminar derame pericárdico. No se observa linfonodos mediastínicos aumentados de tamaño. Corazón de tamaño normal.
Impresión: Focos de condensación bibasales, mayor a derecha. Nódulo sólido en el segmento ápicoposterior, de naturaleza indeterminada. Derrame pleural bilateral leve. Laminar cantidad de líquido pericárdico.